Tomografía computada de tórax
Descripción de hallazgos: Arbol traqueobronquial principal permeable. Leve aumento del derrame pleural moderado a derecha, de aspecto no hemático. Leve derrame pleural izquierdo sin cambios. Atelectasia pasiva de los segmentos basal posterior y basal medial del lóbulo inferior derecho. Atelectasia parcial del segmento basal posterior del lóbulo inferior izquierdo. Persisten las pequeñas opacidades de relleno alveolar periféricas en el segmento posterior del lóbulo superior derecho inespecíficas con leve disminución de su tamaño. Corazón de tamaño normal. Pericardio sin alteraciones. Grandes vasos medistínicos de calibre conservado, permeable. Ya no se observa la vía venosa yugular derecha. Hipodensidad lineal en su interior sospechosa de un trombo. No se identifican linfonodos mediastínicos aumentados de tamaño. Esqueleto torácico sin lesiones.
Impresión: Derrame pleural bilateral de leve mayor cuantía a derecha. Atelectasia y condensaciones de ambos lóbulos inferiores asociado al derrame. Disminución de focos de ocupación de espacio aéreo del segmento posterior del lóbulo superior derecho, que puede estar en contexto de un foco contuso.